Informe de TC de tórax
Descripción de hallazgos: Árbol traqueo-bronquial principal permeable. Pulmones adecuadamente insuflados, sin imágenes de condensación ni nódulos mayores de 3 mm. Extenso enfisema paraseptal y centrolobulillar de predominio apical. Superficies pleurales y pericardio sin alteraciones. Corazón de tamaño normal. Grandes vasos mediastínicos de trayecto y calibre normales. Ateromatosis parcialmente calcificada aórtica. Algunos linfonodos mediastínicos en ventana aortopulmonar, paratraqueal, subcarinal de hasta 9 mm a este último nivel. Esqueleto torácico sin lesiones.
Impresión: Examen sin evidencia de focos de condensación. Moderado Enfisema pulmonar. Ateromatosis aórtica. Algunos linfonodos aumentados de tamaño, hallazgo inespecífico.